Informe de TC de tórax
Hallazgos: Árbol traqueo-bronquial principal permeable. Pulmones sin imágenes de condensación. Persiste el nódulo de 3 mm en segmento apicoposterior del LSI, sin cambios significativos (imagen 85). Superficies pleurales y pericardio sin alteraciones. Corazón de tamaño normal. Grandes vasos mediastínicos de trayecto y calibre normales. No se observan linfonodos mediastínicos aumentados de tamaño. Ganglios axilares izquierdos del de mayor tamaño que en estudios previos, de hasta 10 mm, y asimétricos con el lado contralateral. Esqueleto torácico sin lesiones traumáticas ni destructivas.
Impresión: Control de nódulo pulmonar izquierdo, sin cambios respecto a estudio previo. Adenopatías axilares izquierdas.